Tomografía computada de tórax

Descripción de hallazgos:
Examen técnicamente adecuado, con buena opacificación de la arteria pulmonar y sus ramas. No se observan defectos de llene en el árbol arterial pulmonar compatibles con trombos. Tronco de la arteria pulmonar de 20 mm de diámetro. Cámaras cardiacas de tamaño aumentado a expensas de la aurícula izquierda, con relación VD/VI < 1. Aorta y arteria pulmonar principal de trayecto y calibre conservado. Calcificaciones parietales aórticas. Disminución de calibre de arteria para el segmento posterior del lóbulo superior derecho. Engrosamiento del intersticio intralobulillar con un patrón reticular predominantemente subpleural, de segmentos posteriores, asociado a bronquiolectasias por tracción y escasa panalización. Masa periférica de la región superior del lóbulo inferior derecho, descrita en examen previo, que ha aumentado tamaño, mide 56 x 36 mm, extendiéndose hacia la cisura mayor y con nódulos que se prolongan hacia el hilio ipsilateral. Nódulos en las siguientes ubicaciones apical superior derecho de 9 mmn (imagen 53), nódulo de 7 mm segmento anterior del lóbulo inferior derecho (imagen 150). Enfisema pulmonar centrolobulillar y paraseptal de predominio de lóbulos superiores. Cambios post quirúrgicos de resección del lóbulo inferior izquierdo Conglomerado de adenopatias periesofágicas, hiliares, subcarinales, paratraqueales, prevasculares derechas, las que miden hasta 20 mm de diámetro menor. Superficie pleural levemente engrosada en relación a masa cavitada y con nódulos. Pericardio sin alteraciones. Árbol traqueo-bronquial principal permeable. Esqueleto torácico sin lesiones destructivas evidentes. Signos degenerativos de columna dorsal, sin cambios. Fracturas antiguas de los arcos costales izquierdos, sin cambios. Hernia hiatal

Impresión diagnóstica:
Examen sin evidencias de tromboembolismo pulmonar. Masa neoplásica del lóbulo inferior derecho con compromiso de la superficie pleural, de mayor tamaño que en estudio previo. Adenopatias hiliares y mediastínicas derechas. Enfisema pulmonar con algunos elementos de fibrosis. Resto del examen sin cambios significativos.